Descripción de hallazgos: Árbol traqueo bronquial principal permeable. Pulmones adecuadamente insuflados, sin imágenes de condensación. En el lóbulo superior derecho se observan tres nódulos (imágenes 51, 66 y 67) menores de 4 mm, de aspecto benigno. Superficies pleurales y pericardio sin alteraciones. Corazón de tamaño normal. Grandes vasos mediastínicos de calibre normales, con tronco bovino como variante anatómica. El tronco de la arteria pulmonar mide 29 mm. No se observan linfonodos mediastínicos aumentados de tamaño. Se observan linfonodos aumentados de tamaño axilares bilaterales de hasta 15 mm de diámetro menor. Esqueleto torácico sin lesiones.
Impresión: Adenopatías axilares bilaterales.